Tomografía computada de tórax
Hallazgos: Árbol traqueo-bronquial principal permeable. Pequeños focos de condensación y opacidades en vidrio esmerilado en los lóbulos medio, inferior derecho y pulmón izquierdo. Nódulo completamente calcificado de 5 mm en el segmento posterior del lóbulo superior derecho (imagen 95), benigno. Opacidad nodular subpleural alargada de 6 mm en el segmento basal posterior del lóbulo inferior izquierdo (imagen 234), ya mencionado en informe de tomografía de 2005. No se observa derrame pleural ni neumotórax. Corazón de tamaño normal. No se observa derrame pericárdico. Grandes vasos mediastínicos de calibre y trayecto normales. Ateromatosis calcificada aórtica. No se observa linfonodos hiliares ni mediastínicos aumentados de tamaño. Informado calcificado paratraqueal inferior derecho. Esqueleto torácico sin lesiones traumáticas ni destructivas.
Impresión: Pequeños focos de condensación y áreas en vidrio esmerilado bilaterales que podrían traducir un proceso inflamatorio-infeccioso.